TC DE TÓRAX

HALLAZGOS:
Examen técnicamente adecuado. Imagen lineal en el origen de la arteria para el segmento posterior del LSD y en la arteria para el lóbulo inferior derecho, en las cuales se observaban trombos en el examen previo El tronco de la arteria pulmonar es de calibre conservado, mide hasta 23 mm. La relación VD/VI es menor a 1. Arterias bronquiales de calibre normal. Árbol tráqueo-bronquial principal permeable. Grandes vasos mediastínicos de trayecto y calibre normal. Pulmones bien insuflados, sin sombras de condensación ni nódulos. Banda atelectásica en segmento superior del LID, residual del foco de condensación (infarto) visible en examen anterior. No se observa derrame pleural. No se observa linfonodos mediastínicos aumentados de tamaño. Corazón de tamaño normal. Callos óseos costales bilaterales en 3ª, 4ª y 5ª costillas y esternal.

IMPRESIÓN DIAGNÓSTICA:
Trombos crónicos en rama para el segmento posterior del LSD y arteria para el lóbulo inferior derecho. Banda cicatricial-residual en sitio de infarto pulmonar del LID.